HALLAZGOS: Árbol traqueo-bronquial principal permeable. Pulmones poco insuflados, con atelectasias en los segmentos basales posteriores de ambos lóbulos inferiores. Opacidades lineales en el aspecto posterior del lóbulo superior derecho, posiblemente por decúbito e hipoinsuflación. No observo focos de condensación ni nódulos de aspecto sospechoso. Superficie pleural y pericardio sin alteraciones. Corazón de tamaño normal. Extensas calcificaciones en vasos coronarios. Adelgazamiento e infiltración adiposa de la pared ventricular izquierda en la región apical. Grandes vasos mediastínicos de calibre normal. El tronco de la arteria pulmonar mide 30 mm. Algunas placas ateromatosas calcificadas aórticas. No observo linfonodos mediastínicos mayores a 10 mm. No se identifican lesiones óseas traumáticas ni destructivas en el esqueleto torácico.
IMPRESIÓN DIAGNÓSTICA: Leve ateromatosis aórtica. Enfermedad ateromatosa de vasos coronarios, con imagen sugerente de infarto antiguo.